TC de tórax

Descripción de hallazgos:
Examen técnicamente adecuado, con buena opacificación del tronco arterial pulmonar y sus ramas. No se identifican defectos de llene del árbol arterial pulmonar sugerentes de trombos. El tronco de la arteria pulmonar es de calibre normal, mide 21 mm. Corazón de tamaño normal, con relación VD / VI menor a 1. Como variante anatómica se observa una arteria subclavia derecha aberrante con trayecto retrotraqueal. Resto de grandes vasos mediastínicos de trayecto calibre normal, permeables. Pleura y pericardio sin alteraciones. No se observan linfonodos mediastínicos ni hiliares aumentados de tamaño. Cambios residuales de esofagostomía en la región cervical inferior izquierda. Traqueostomía in situ. Tráquea y bronquios principales permeables, con algunas secreciones traqueales. Tenues dilataciones bronquiales cilíndricas en lóbulos inferiores, sin variaciones. Atelectasias subsegmentarias bibasales. No se observan focos de condensación pulmonar. Tampoco nódulos pulmonares sospechosos. Hernia diafragmática posterior derecha, con protrusión de tejido adiposo intraabdominal. No se evidencian lesiones óseas de aspecto agresivo.

Impresión diagnóstica:
Examen negativo para tromboembolismo pulmonar. Atelectasias subsegmentarias bibasales. Cambios quirúrgicos de esofagostomía y traqueostomia, sin variaciones.